TC de tórax

Antecedentes clínicos:
Enfermedad pulmonar intersticial. Obs tromboembolismo pulmonar.

Hallazgos:
En el territorio vascular pulmonar no se observan defectos de llene que sugieran trombos. Aumento de calibre de la arteria pulmonar, mide 36 mm. Corazón aumentado de tamaño a expensas de las cavidades derechas. No se observan trombos intracavitarios. Reflujo a la vena cava inferior. Aorta torácica de trayecto y calibre conservado. Placas de ateroma en la pared aórtica. Linfonodos mediastínicos discretamente aumentados de tamaño. Esófago normal. Tráquea y bronquios permeables. Parénquima: Enfermedad pulmonar intersticial con patrón de neumonía intersticial usual. No se observan focos de condensación o nódulos sospechosos. Pleura normal. Estructura ósea: Cambios degenerativos de columna dorsal. Pared torácica: Sin hallazgos.

Impresión:
Examen sin hallazgos sugerentes de tromboembolismo pulmonar. Enfermedad pulmonar intersticial concordante con UIP. Signos de hipertensión pulmonar.